ANTECEDENTES: Derrame pleural. Obs secundario a atelectasias. DHC por Hepatitis autoinmune. CPP. Derrame pleural izquierdo. Ascitis. Se dispone de tomografía de tórax del 11 de marzo de 2020 para comparar.
DESCRIPCIÓN DE HALLAZGOS: Vía aérea central principal permeable. No se observan focos de condensación ni nódulos sospechosos. Se ha resuelto el derrame pleural izquierdo. No se observa derrame pleural derecho. Disminución significativa de las atelectasias. Actualmente sólo se aprecian finas bandas subsegmentarias en lóbulo medio, en segmento superior del lóbulo inferior derecho y en segmento antero medial del lóbulo inferior izquierdo. Corazón de tamaño global conservado. Pericardio con mínimo derrame. Densidad del miocardio mayor al pool vascular de la cámaras cardíacas, lo que refleja signos tomográficos de anemia. Grandes vasos mediastínicos de calibre conservado. Catéter venoso central derecho, con extremo distal insinuado en aurícula derecha. No observo adenopatías mediastínicas, hiliares ni axilares. La adenopatía paratraqueal superior derecha actualmente es de tamaño normal, mide 9 mm. (antes 13 mm). Esqueleto torácico sin lesiones óseas de aspecto agresivo. Cambios de aspecto edematoso del celular subcutáneo de la pared torácica.
IMPRESIÓN: Disminución significativa del compromiso atelectásico, sólo persistiendo finas bandas subsegmentarias bilaterales. Resolución del derrame pleural izquierdo. Mínimo derrame pericárdico. Cambios edematosos de la pared torácica.